Hallazgos:
En el segmento basal posterior del lóbulo inferior izquierdo se observa una masa de contornos irregulares y espiculadas de 3,6 cm de diámetro en el eje mayor en el plano sagital. Presenta imágenes de broncograma en su espesor. Contacta la superficie pleural. Se realiza estimación cuantitativa de enfisema dando valores de 16% para el pulmón izquierdo y 15% para el pulmón derecho. El volumen del pulmón izquierdo se estima en 3 litros 300 y el pulmón del derecho 3 litros 900. Adenopatías para aórticas de 1,6 cm de diámetro en el eje menor. También se observa algunos linfonodos paratraqueales, no mayores de 10 mm en el eje menor. Cámaras cardiacas de tamaño normal. Grandes vasos mediastínicos sin alteraciones, salvo algunas placas calcificadas de las paredes aórticas. Calcificaciones de arterias coronarias.

Impresión:
Masa en el lóbulo inferior izquierdo altamente sospechoso de lesión maligna. Adenopatía mediastínica ipsi lateral a la lesión pulmonar. Ateromatosis aórtica. Enfisema pulmonar moderado.